DESCRIPCIÓN DE HALLAZGOS:
Tráquea y bronquios permeables. No se observa focos de condensación. Áreas de retículo subpleural, asociadas a algunas bandas parenquimatosas y bronquiolectasias predominantemente en segmentos superior y basal posterior del LID. Focos bilaterales de enfisema centroacinar leve. No se observa nódulos sospechosos, ni presencia de linfonodos mediastínicos aumentados de tamaño. No se observa derrame pleural ni pericárdico. Corazón de tamaño normal. Calcificaciones parietales en coronarias, arco aórtico, aorta descendente y subclavia derecha Presencia de variante anatómica arco aórtico bovino. No se identifica la vena yugular interna izquierda ni la porción medial de la vena subclavia izquierda. El contraste ingresa por múltiples colaterales de la pared torácica anterior. Espondilosis dorsal severa con esclerosis de cuerpos vertebrales. Lesiones descritas en vertebras cervicales inferiores, sin cambios Calcificaciones mamarias derechas. Resto del examen sin cambios significativos.

IMPRESIÓN:
Sin presencia de nódulos ni adenopatías sospechosos de diseminación metastásica. Enfisema centrolobulillar y fibrosis pulmonar leves. Signos de trombosis venosa crónica subclavia y yugular izquierda. Ateromatosis coronaria, aórtica y subclavia derecha.